TOMOGRAFÍA COMPUTADA DE TÓRAX

HALLAZGOS:
Adecuada opacificación de la arteria pulmonar y sus ramas principales. No identifico defectos de llene sugerentes de tromboembolismo pulmonar. Corazón de tamaño normal, con relación VD VI menor de 1. Tronco la arteria pulmonar de 23 mm. Aorta torácica de calibre conservado, con algunas placas calcificadas en el arco. Troncos supraaórticos elongados. Pericardio fino, sin derrame. Superficies pleurales sin alteraciones. Árbol traqueobronquial principal permeable. Pulmones hipoinsuflados, sin focos de condensación ni nódulos sospechosos. Quiste aéreo del aislado en lóbulo inferior izquierdo de 8 mm. Tenues opacidades en vidrio esmerilado de aspecto posterior del lóbulo inferior izquierdo, de aspecto hipoinsuflatorio. Linfonodos del mediastino menores de 10 mm. Linfonodo epipericárdico derecho mide 7 mm, sin cambios. Esqueleto torácico sin lesiones de aspecto agresivo.

IMPRESIÓN:
Examen sin signos de tromboembolismo pulmonar. Ateromatosis aórtica.